Hallazgos: Foco de ocupación del espacio aéreo en el segmento apical del lóbulo superior derecho de contornos espiculados que mide 4,4 x 3,8 cm Ha aumentado de tamaño al comparar con estudio del año 2007, medía 3,8 x 2,8 cm. Se asocia a broncograma con engrosamiento y leve dilatación bronquial en su espesor. Opacidades en vidrio esmerilado centro lobulillares y de distribución peribronquial en el lóbulo medio y en el lóbulo inferior derecho, con moderado engrosamiento bronquial en ambos segmentos. Pequeñas opacidades nodulares con morfología de árbol en brote en ambos lóbulos previamente descritos. También se observan signos inflamatorios en el lóbulo inferior izquierdo con engrosamiento bronquial. Superficies pleurales normales. La aorta ascendente mide 30 mm. y la descendente 26 mm. El tronco de la arteria pulmonar principal mide 27 mm. Placas calcificadas en aorta y arterias coronarias. Linfonodos mediastínicos sin alteración. Cálculos vesiculares parcialmente calcificados, el mayor de ellos 2,5 cm.
Impresión: Foco de ocupación del espacio aéreo en el lóbulo superior derecho que ha aumentado de tamaño al comparar con estudio del año 2007. Signos de bronquiolitis infecciosa. En el diagnóstico diferencial incluye una neoplasia pulmonar con infección sobreagregada y una TBC reactivada. Arteriosclerosis aórtica y de arterias coronarias.